DESCRIPCIÓN DE HALLAZGOS: Árbol traqueo-bronquial principal permeable. No se observan imágenes de condensación ni nódulos sospechosos. Opacidades bibasales de aspecto atelectásico. Leve enfisema pulmonar centroacinar de predominio en lóbulos superiores. Leve cantidad líquido pericárdico. Distancia mínima borde posterior del esternón - ventrículo derecho de 16 mm. Superficies pleurales sin alteraciones. Corazón de tamaño normal. Calcificaciones en vasos coronarios. Aorta torácica de calibre normal. Placas calcificadas en aorta descendente y arteria subclavia izquierda. No se identifican placas cálcicas en la aorta ascendente. Tronco arterial pulmonar de 25 m. No se identifican linfonodos mediastínicos aumentados de tamaño. Esqueleto torácico sin lesiones infiltrativas ni destructivas evidentes.
IMPRESIÓN: Leve enfisema pulmonar. Ateromatosis coronaria. Leve ateromatosis aórtica y de vasos supraaórticos, no identificando placas cálcicas en aorta ascendente. Mínimo líquido pericárdico.